TOMOGRAFÍA COMPUTADA DE TÓRAX

HALLAZGOS:
Arteria pulmonar adecuadamente contrastada, de calibre normal. En la arteria para el segmento posterior del lóbulo superior derecho se observa un defecto de llene periférico que ocupa parte del lumen. No se observa otras imágenes sugerentes de tromboembolismo. Aorta permeable, de calibre conservado con algunas placas de ateroma calcificadas en su pared. Calcificaciones valvulares aórticas. Corazón aumentado de tamaño en forma global. Tráquea y bronquios principales permeables. No observo adenopatías mediastínicas. Calcificaciones de arterias coronarias. Y del plano valvular aortico. Leve derrame pleural derecho asociado a atelectasia casi completa del lóbulo inferior ipsilateral. Enfisema paraseptal.

IMPRESIÓN:
Hallazgos compatibles con tromboembolismo subsegmentario posterior del lóbulo superior derecho. Leve derrame pleural derecho y atelectasia del lóbulo inferior ipsilateral. Mínimo enfisema. Ateromatosis cálcica aórtica y coronaria. Signos de esclerosis de la válvula aortica. Cardiomegalia.